TC de tórax
Hallazgos: Vía aérea principal permeable. Enfisema pulmonar leve. Mayor extensión de las opacidades en vidrio esmerilado bilaterales, actualmente comprometen todos los segmentos pulmonares, sin predominio definido y con distribución preferentemente periférica. No se observan focos de condensación. Bandas atelectásicas posteriores bilaterales. No se observa derrame pleural. Corazón de tamaño normal. Ateromatosis coronaria. Resolución del derrame pericárdico laminar. Dilatación del tronco de la arteria pulmonar de hasta 35 mm, así como de sus ramas principales, de similar magnitud. Restantes grandes vasos mediastínicos de calibre normal. Ateromatosis aórtica y de vasos supraaórticos. Vía venosa en vena cava superior. Mayor tamaño de linfonodos mediastínicos e hiliares, con adenopatía hiliar izquierda de 10 mm. No se observan lesiones óseas de aspecto agresivo. Fractura del cuerpo vertebral T12, sin cambios.
Impresión: Aumento del compromiso pulmonar bilateral compatible con neumonía por COVID-19. Dilatación del tronco de la arteria pulmonar y sus ramas principales, sin cambios.